Descripción de hallazgos: Árbol traqueo bronquial principal permeable. Tubo endotraqueal con extremo distal a 4 cm de la carina. Pulmones adecuadamente insuflados con extensas opacidades difusas de predominio en vidrio esmerilado y algunas áreas de consolidación, distribución asimétrica de predominio en lóbulos inferiores y pulmón derecho, asociado a broquiolectasias por tracción, quistes y panalización hacia el segmento posterior del LSD. Superficies pleurales y pericardio sin alteraciones. Cardiomegalia. Grandes vasos mediastínicos de trayecto y calibre normales. La aorta ascendente mide 32 mm y la descendente mide 29 mm diámetro, con placas ateromatosas calcificadas en su pared. El tronco de la arteria pulmonar mide 29 mm. Placas ateromatosas en vasos carotideos y arterias coronarias. Adenopatías mediastínicas aumentadas de tamaño, de hasta 13 mm en ubicación hiliar derecha, con finas calcificaciones. Sonda nasogástrica en esófago torácico con extremo distal en estómago. Incidentalmente se observa aerobilia
Impresión: Compromiso pulmonar difuso de predominio relleno alveolar, que sugiere etiología infecciosa o daño alveolar difuso en el contexto de exacerbación de enfermedad insterticial fibrosa. Elementos de fibrosis pulmonar. Ateromatosis aórtica, carotídea y en arterias coronarias. Aerobilia.